TC de tórax
Hallazgos: Tráquea y bronquios principales permeables. Pulmones adecuadamente insuflados. No se observan focos de condensación. Pequeños nódulos bilaterales calcificados menores a 4 mm. Pleuras y pericardio normales. Corazón de tamaño normal. Grandes vasos mediastínicos de calibre y trayecto conservado. Linfonodos mediastínicos e hiliares de tamaño y características normales. Hernia hiatal paraesofágica. Nódulo tiroideo izquierdo.
Impresión: Sin evidencias de foco infeccioso pulmonar.